Informe de TC de tórax

Hallazgos:
Árbol traqueo-bronquial principal permeable. No se observa focos de condensación. Atelectasia subsegmentaria basal izquierda. Persiste opacidad focal en vidrio esmerilado en el segmento apical de lóbulo superior izquierdo de aspecto residual, sin cambios (imagen 40) Persiste un nódulo pulmonar subpleural, en el lóbulo inferior derecho, de 4 mm (imagen 96) y otro en el segmento apico-posterior del lóbulo superior izquierdo, de 3 mm (Imagen 66), ambos sin cambios. No han aparecido nuevos nódulos. No se observa derrame pleural. Grandes vasos mediastínicos permeables y de calibre normal. Mínima ateromatosis aórtica. Corazón de tamaño normal. Pericardio sin derrame. Linfonodos mediastínicos sin cambios. Reservorio subcutáneo pectoral izquierdo con catéter con extremo distal insinuado vena cava superior. Esqueleto torácico sin lesiones destructivas.

Impresión:
Pequeños nódulos pulmonares bilaterales y opacidad focal en el lóbulo superior izquierdo sin variaciones.